ANTECEDENTES:
Sospecha de infiltrados pulmonares. Se dispone de tomografías reciente para comparar, la más reciente del 15 de julio de 2020 (hace 9 días).

DESCRIPCIÓN DE HALLAZGOS:
Artefacto de movimiento e hipoinsuflación. Vía aérea principal permeable, con algunas secreciones en tráquea alta. Moderado derrame pleural bilateral mayor a derecha y que ha disminuido discretamente a izquierda, con densidad de agua y sin signos de loculación. Disminución de densidad y similar distribución de las imágenes de condensación, con persistencia de las opacidades en vidrio esmerilado parcheados peribroncovasculares bilaterales, al igual que el engrosamiento septal liso. No han aparecido nuevos focos de condensación. Grandes vasos mediastínicos sin cambios. Vía venosa yugular derecha con extremo distal en vena cava superior. Corazón de tamaño normal, sin derrame pericárdico significativo. Cambios post cirugía cardíaca, en particular no identifico colecciones mediastínicas o en relación al sitio de esternotomía, neumomediastino ni neumotórax. Electrodos de estimulación epipericárdicos abandonados. Linfonodos mediastínicos de hasta 10 mm, sin cambios. Sin lesiones óseas de carácter agresivo. Sonda enteral avanzada al abdomen.

IMPRESIÓN:
Disminución de las imágenes de condensación bilaterales, que dado su evolución impresionan más bien de origen congestivo. Persistencia del moderado derrame pleural bilateral. Cambios postquirúrgicos de cirugía cardíaca, sin signos de complicación. Resto del estudio sin nuevos hallazgos